Informe de TC de tórax

Descripción de hallazgos:
Vía aérea principal permeable. Densidades pulmonares mal delimitadas en ambos vértices, asociada a algunas bronquiectasias y fenómenos de retracción. Opacidades parenquimatosas reticulares de predominio periférico y basal, asociadas a bronquiolectasias por tracción. Foco de panalización en el lóbulo inferior izquierdo. Nódulos pulmonares bilaterales calcificados en los lóbulos superiores. No se observa derrame pleural ni neumotórax. Pequeños focos de engrosamiento pleural en los lóbulos superiores, con algunas calcificaciones. Grandes vasos mediastínicos de calibre conservado, placas de ateroma parietales calcificadas aórticas y en troncos supraaórticos. Corazón de tamaño normal. Linfonodos mediastínicos de tamaño normal. Gran hernia hiatal con parte del fondo gástrico en el tórax. Imágenes quísticas renales izquierdas de hasta 25 mm.

Impresión:
Enfermedad pulmonar difusa, con elementos de fibrosis, con patrón de posible UIP. Ateromatosis cálcica aórtica y de troncos supraaórticos. Hernia hiatal por deslizamiento.